Hallazgos:
Árbol tráqueo-bronquial principal permeable. Los nódulos pulmonares sólidos bilaterales, permanecen estables con respecto a estudio previo, el mayor de 5 mm en segmentp basal lateral de LID. Leve enfisema centrolobulillar y paraseptal de predominio en lóbulos superiores, asociado a escasas imágenes de fibrosis cortical. No se observan imágenes de condensación ni derrame pleural. Corazón de tamaño normal. Grandes vasos mediastínicos de trayecto y calibre normal. Ateromatosis aórtica y coronaria. No se observa linfonodos mediastínicos aumentados de tamaño. Lesiones óseas

Impresión diagnóstica:
Nódulos pulmonares bilaterales que cumplen criterio de benignidad (mas de dos años estables en tamaño). Enfisema pulmonar. Ateromatosis aórtica y coronaria.